TOMOGRAFÍA COMPUTADA DE TÓRAX

DESCRIPCIÓN DE HALLAZGOS:
En el territorio vascular pulmonar no se observan defectos de llene que sugieran tromboembolismo. El tronco de la arteria pulmonar es de calibre normal, mide 17 mm. Corazón de tamaño normal. La relación ventrículo derecho-ventrículo izquierdo es menor de 1. No se observan trombos intracavitarios. Arterioesclerosis de aorta torácica. Significativa disminución del calibre de la aorta descendente en su región distal cercana al hiato, donde alcanza un diámetro de la luz de 9 mm. La aorta ascendente es de calibre normal, mide 29 mm, el cayado aórtico mide 27 mm y la aorta descendente proximal 25 mm. Troncos supraaórticos permeables y de calibre conservado. Leves cambios ateromatosos en el origen de la subclavia izquierda. Tráquea y bronquios permeables, de calibre conservado. Leve engrosamiento bronquial basal. No se observan focos de condensación ni nódulos sospechosos. Pequeño quiste enfisematoso aislado en el lóbulo inferior izquierdo. No se observa derrame pleural.

IMPRESIÓN:
Examen sin hallazgos sugerentes de tromboembolismo pulmonar. Arterioesclerosis aórtica. Estenosis de aorta descendente distal.